Hallazgos: En el tronco de la arteria pulmonar y extendiéndose hacia ambas ramas principales se observa un trombo que disminuye de calibre ambas ramas al menos en un 50%. En los lóbulos superiores se observan algunos trombos marginales específicamente en tronco anterior y arteria para el segmento anterior del lóbulo superior izquierdo. La trombosis de los troncos principales se extiende hacia los lóbulos inferiores los cuales se observan sin flujo a través de las arterias pulmonares y se visualizan arterias bronquiales dilatadas a este nivel. Arterias del lóbulo medio permeables. El tronco de la arteria pulmonar principal mide 31 mm. Corazón aumentado de tamaño a expensas principalmente de las cavidades derechas. Hipertrofia ventricular derecha. La relación VD-VI es mayor de 1. En la aurícula derecha se visualiza un trombo cercano a la orejuela que mide 2,5 cm. y en el ventrículo izquierdo se observa un trombo de morfología alargada que mide 4 x 1,2 cm. Desviación paradojal del septum interventricular al lado izquierdo. Aumento de calibre de las venas cavas especialmente vena cava inferior con reflujo que se extiende hacia las venas hepáticas. Importante dilatación de arterias bronquiales de ambos lados, el diámetro de hasta 4 mm. Tubo traqueal bien situado. Sonda enteral avanzada al abdomen. Leve derrame pleural bilateral. Bandas atelectásicas basales bilaterales. Perfusión en mosaico en el parénquima del lóbulo superior izquierdo. Pequeño foco de condensación en el segmento apico posterior del lóbulo superior izquierdo y leve subpleural asociada al derrame pleural previamente descrito.
Impresión diagnóstica: Hallazgos compatibles con tromboembolismo pulmonar crónico. Signos de sobrecarga ventricular derecha e hipertensión pulmonar Trombos intracavitarios en aurícula y ventrículo derecho. Derrame pleural bilateral y leve condensación subpleural asociada al derrame.